Informe de TC de tórax
Descripción de hallazgos: El extenso derrame pleural derecho prácticamente ha desaparecido, actualmente sólo se observa derrame laminar en la región basal y leve neumotórax en el segmento superior del lóbulo inferior derecho. No se observa derrame pleural a izquierda. Vía aérea principal permeable. No se observa focos de condensación. Atelectasias subsegmentarias derechas, especialmente en el lóbulo inferior, y en la língula. No se observa nódulos pulmonares sospechosos. Imágenes aisladas de enfisema centrolobulillar. Grandes vasos del mediastino permeables y de calibre normal. Prominencia algunas arterias bronquiales superiores hasta 3 mm. Corazón de tamaño normal. No se observa derrame pericárdico. Linfonodos mediastínicos de tamaño normal. Linfonodos hiliares derechos de hasta 10 mm. Esqueleto torácico sin lesiones destructivas. Mínimo enfisema de partes blandas en pared torácica derecha.
Impresión: Leve hidroneumotórax derecho. Adenopatías hiliares derechas.